Tomografía computada de tórax

Antecedentes:
Nódulos pulmonares. Control.

Descripción de hallazgos:
Persisten los numerosos nódulos y opacidades nodulares bilaterales sin cambios al comparar con estudio previo. El mayor de ellos se ubica en la língula, mide 8 mm. No se observa derrame pleural. Corazón y grandes vasos sin cambios. Linfonodos hiliares y mediastínicas de tamaño normal. No se identifican lesiones óseas.

Impresión:
Nódulos pulmonares sin cambios al comparar con estudio previo. A.